Informe de TC de tórax
Hallazgos: Árbol tráqueo-bronquial principal permeable. Han aparecido nuevos nódulos pulmonares, ubicados en las siguientes localizaciones - Segmento apicoposterior del LSI subpleural de 18 mm. - Segmento superior del LID de 21 mm, - Segmento lateral LMD de 5 mm. En la zona donde se encontraba el nódulo pulmonar resecado del lobulo superior izquierdo se observa una banda densa de aspecto cicatricial. En el extremo de esta banda se observa un componente nodular de contorno espiculado, de 12 mm de diámetro ¿recidiva? Grandes vasos mediastínicos de trayecto y calibre normal, permeables. Calcificaciones parietales de aorta torácica y de coronarias. .No se observa derrame pleural. No se observa linfonodos mediastínicos aumentados de tamaño. Corazón de tamaño normal.
Impresión: Nódulos pulmonares de aparición reciente, compatible con compromiso secundario. Densidad de aspecto cicatricial en la zona de reseccion de metastasis del LSI, con componente nodular de naturaleza indeterminada ¿recidiva? Calcificaciones parietales de aorta torácica y de coronarias.